Tomografía computada de tórax

Hallazgos:
Árbol traqueo-bronquial principal permeable. Pulmones adecuadamente insuflados, sin imágenes de condensación. No han aparecido nódulos sospechosos. Superficies pleurales y pericardio sin alteraciones. Corazón de tamaño normal. Grandes vasos mediastínicos de trayecto y calibre normales. El tronco de la arteria pulmonar mide 29mm. Placas ateromatosas aórticas calcificadas No se observan linfonodos mediastínicos aumentados de tamaño. Esqueleto torácico sin lesiones sospechosas. Fracturas costales derechas con signos de consolidación. Pequeña hernia diafragmática derecha con contenido adiposo.

Impresión:
Control de Ca. Renal operado, sin signos de compromiso secundario toracico.